HALLAZGOS: Árbol traqueo-bronquial principal permeable, con engrosamiento parietal bronquial difuso. Sin imágenes de condensación ni nódulos sospechosos. Enfisema paraseptal sustancial y centrolobulillar moderado, de predominio hacia los ápices pulmonares. Leve derrame pleural derecho y laminar izquierdo. Atelectasia en la regiones posteriores de los lóbulos inferiores. Corazón con aumento de tamaño de la aurícula izquierda, sin derrame pericárdico. Calcificación parietal coronaria y mitral. Llama la atención en la región sub valvular mitral, una imagen nodular hipodensa que pasa a la aurícula izquierda a través del plano auriculoventricular, que pudiera corresponder a un nódulo o ser solo artefactual de los músculos papilares por movimiento cardíaco en este estudio no gatillado. Dilatación de la aorta ascendente, mide 42 mm. Ateromatosis parcialmente calcificada aórtica. Adenopatía retrotraqueal, subcarinal e hiliares derechas de hasta 11mm. Esqueleto torácico sin lesiones infiltrativas ni traumáticas.
IMPRESIÓN: Enfisema pulmonar moderado-severo. Pequeñas adenopatías mediastínicas e hiliares, inespecíficas. Ateromatosis aorto-coronaria. Dilatación de aorta ascendente y aurícula izquierda. Engrosamiento nodular subvalvular mitral, que pudiera corresponder a un nódulo o ser artefactual, que se sugiere caracterizar con ultrasonido. Mínimo derrame pleural bilateral.